TC DE TÓRAX
DESCRIPCIÓN DE HALLAZGOS: Vía aérea tráqueo bronquial principal permeable. Pequeña impactación mucosa en bronquio segmentario basal en lóbulo inferior izquierdo. Pulmones bien insuflados. No se observan imágenes de condensación. fibrosis focal posicional del lóbulo inferior derecho en relación a osteofitos vertebrales. Nódulos subpleurales en el segmento lateral del lóbulo medio y en el segmento basal lateral del lóbulo inferior izquierdo, que miden 6 y 4 mm respectivamente, con características de linfonodos . No se observa derrame ni engrosamientos pleurales. No hay derrame ni calcificación del pericardio. Grandes vasos permeables, de trayecto conservado. Calcificación leve del arco aórtico. Tronco de la arteria pulmonar mide 28 mm. Corazón de tamaño normal. Calcificaciones leves del anillo mitral. No se observan adenopatías mediastínicas. Nódulos tiroideos bilaterales, el mayor de ellos derechos de 15 mm.
IMPRESIÓN: Sin evidencia de lesión neoplásica primaria intratorácica. Bocio nodular.